TC de tórax
Hallazgos: Vía aérea vesical permeable. Tenues opacidades en vidrio esmerilado en los lóbulos inferiores, algo predominantes en el segmento basal anteromedial del lóbulo inferior izquierdo. Similar tamaño y número de los nódulos pulmonares bilaterales. En particular, se observa: Nódulo sólido de 5 mm en el segmento basal anterior del lóbulo inferior derecho (imagen 168). Nódulo sólido de 5 mm en el segmento lingular inferior (imagen 164). Nódulo sólido de 3 mm en el segmento basal lateral del lóbulo inferior izquierdo (imagen 191). Nódulo en vidrio esmerilado de 5 mm del lóbulo superior izquierdo (imagen 96). Banda atelectásica en el lóbulo superior izquierdo, sin cambios. No se observa derrame pleural. Corazón de tamaño normal. No se observa derrame pericárdico. Grandes vasos mediastínicos de calibre normal, permeables. Conglomerado adenopático hiliar derecho, linfonodo hiliar izquierdo de 8 mm y adenopatía subcarinal de 12 mm, sin cambios. Adenopatías axilares bilaterales de hasta 16 mm a izquierda, sin variaciones. No se observan lesiones óseas de aspecto agresivo.
Impresión diagnóstica: Estabilidad en tamaño y número de los nódulos pulmonares bilaterales, de naturaleza indeterminada. Adenopatías hiliares bilaterales, subcarinal y axilares bilaterales, de similar tamaño. Resto del estudio sin cambios.